Tomografía computada de tórax

Descripción de hallazgos:
Se logra con buena opacificación de la arteria pulmonar con sus ramas y adecuada contraste en aorta torácica. No se observan defectos de llene en el árbol arterial pulmonar compatibles con trombos. Corazón de tamaño normal, con relación VD/VI <1. Tronco de la arteria pulmonar mide 26 mm. Grandes vasos mediastínicos de calibre y trayecto normales. Aorta de calibre y trayecto conservado todos sus segmentos visualizados. No se identifican arterias bronquiales dilatadas. Árbol traqueo-bronquial principal permeable. No se identifican imágenes de condensación. Escasas opacidades en vidrio esmerilado parcheadas ubicadas en el segmento basal posterior del lóbulo inferior derecho. Nódulo de 4 mm en el segmento lateral del lóbulo inferior derecho de morfología triangular y adosado (Imagen 178), con el aspecto de un linfonodo intrapulmonar. Superficie pleural y pericardio sin alteraciones. No se observan linfonodos mediastínicos aumentados de tamaño. Esqueleto torácico sin lesiones traumáticas ni infiltrativas evidentes.

Impresión diagnóstica:
Examen sin evidencias de tromboembolismo pulmonar. Escasas opacidades en vidrio esmerilado basales derechas que pueden ser de origen inflamatorio/infeccioso. Dado los antecedentes de referencia también pueden corresponder a pequeños focos de hemorragia.